TC de tórax
Hallazgos: Árbol traqueo bronquial principal permeable. No observo focos de condensación. La gran mayoría de los nódulos previamente descritos han aumentado de tamaño, por ejemplo, los dos nódulos pulmonares de lóbulo inferior derecho medida anteriormente 4 y 2 mm, actualmente miden 6.5 y 4 mm respectivamente (imagen 93). Además han aparecido múltiples nódulos pulmonares en ambos campos pulmonares, los mayores a derecha de 6 mm en el segmento lateral del lóbulo medio y a izquierda de 3.5 mm en el segmento ápico posterior (imagen 33). Persisten las atelectasias subsegmentarias en la língula. Corazón de tamaño normal. No se observa derrame pleural ni pericárdico. Grandes vasos mediastínicos sin cambios. Catéter venoso izquierdo, con su extremo distal en vena cava superior. No se observan linfonodos mediastínicos ni hiliares aumentados de tamaño. Linfonodo retrocrural de 10 mm persiste sin cambios. El esqueleto torácico no presenta lesiones óseas traumáticas ni destructivas.
Impresión diagnóstica: Nódulos pulmonares bilaterales, algunos de los cuales han aumentado de tamaño y otros nuevos se han hecho evidentes, compatibles con implantes secundarios. Resto del examen sin cambios significativos a consignar.